Tomografía computada de tórax
Hallazgos: No se observa nódulos o masas pulmonares. No se observa signos de recidiva local a nivel del muñón del lobulo inferior izquierdo. No se observa linfonodos mediastínicos aumentados de tamaño. Las estructuras vasculares mediastínicas y el corazón se observan de características morfológicas normales. No se observa lesiones en el esqueleto visible. En cuadrantes superiores de la mama izquierda se observa una imagen nodular de 13 mm. de diámetro, sin cambios con respecto a examen previo. Cateter de quimioterapia en vena cava superior.
Impresión: Lobectomía inferior izquierda. Sin evidencias de recidiva . Nódulo mamario izquierdo.